Descripción de hallazgos: Pulmones de volumen levemente disminuido. Presencia de neumotórax moderado a izquierda y leve a derecha, asociado a la presencia de adherencias pleurales. Árbol traqueo bronquial principal permeable. Compromiso pulmonar difuso con áreas de panalización de distribución periférica, que compromete todos los lóbulos con predominio de lóbulos inferiores, asociados a áreas de enfisema. No observo derrame pleural. Aorta y arteria pulmonar de calibre normal. Adenopatías en ubicación paratraqueal inferior y subcarinales sin cambios con respecto a examen previo. Corazón de tamaño normal. En los cortes que incluyen abdomen persiste aerobilia en radículas izquierdas sin cambios.
Impresión: Neumotórax moderado a izquierda y leve a derecha. Enfisema asociado a fibrosis con panalización predominante por lo que es compatible con UIP. Aerobilia.